Hallazgos: Vía aérea principal permeable. No se observa focos de condensación. Engrosamiento septal liso bilateral. No se identifica nódulos de aspecto sospechoso. Moderado derrame pleural derecho y leve a izquierda. Grandes vasos mediastínicos de calibre conservado. No se observa placas ateromatosas calcificadas en la raíz aórtica ni en la aorta ascendente. Corazón de tamaño normal. Moderado derrame pericárdico. No se observa linfonodos mediastínicos menores de 10 mm. Prótesis mamarias bilaterales. Esqueleto torácico sin lesiones traumáticas o infiltrativas. Disminución difusa de la densidad hepática.
Impresión: Signos de edema pulmonar. Derrame pleural bilateral mayor a derecha. Moderado derrame pericárdico. Esteatosis hepática difusa.